Informe de TC de tórax
Hallazgos: Examen limitado por presencia de artefacto de movimiento originado por la paciente. Árbol traqueo-bronquial principal permeable. Pulmones adecuadamente insuflados. No se observan imágenes de condensación. Densidades lineales de aspecto residual en el lóbulo medio.. lingula y lóbulo superior derecho. Pequeños nódulos pulmonares bilaterales de naturaleza indeterminada, estables en tamaño. Superficies pleurales y pericardio sin alteraciones. Corazón levemente aumentado de tamaño. Calcificaciones de arterias coronarias. Grandes vasos mediastínicos de trayecto y calibre normales. Ateromatosis cálcica de la aorta. Actualmente no se observan linfonodos aumentados de tamaño en mediastino ni en regiones axilares. Pequeña hernia diafragmática posterior derecha sin alteraciones. Esqueleto torácico sin lesiones.
Impresión: Sin evidencias de adenopatias mediastinicas e hiliares. Nódulos pulmonares de naturaleza indeterminada estables. Ateromatosis cálcica de la aorta y de arterias coronarias.